TC de tórax

Hallazgos:
Arbol traqueobronquial permeable. Pulmones adecuadamente insuflados, no se observan imágenes de condensación. Los nódulos pulmonares visibles en estudio anterior no presentan cambios. Ha aparecido un nódulo de 3 mm de diámetro ubicado en la periferia del segmento lateral del lóbulo medio. Superficies pleurales y pericardio sin alteraciones. Corazón de tamaño normal. Grandes vasos mediastínicos de trayecto y calibre normales. Aorta ascendente mide 32 mm y la descendente 24 mm de diámetro. Tronco de la arteria pulmonar 30 mm de diámetro. No se observa linfonodos mediastínicos aumentados de tamaño. Esófago torácico levemente dilatado con contenido en su interior. Esqueleto torácico sin alteraciones.

Impresión:
Pequeños nódulos pulmonares sin cambios. Pequeño nódulo en el lóbulo medio no presente en estudios previos.